Hallazgos:
Árbol tráqueo-bronquial principal permeable. Pulmones poco insuflados. Incontables nódulos pulmonares de hasta 12 mm., bilaterales, distribuidos al azar, con aspecto de implantes secundarios. No se observa derrame pleural. No se observa linfonodos mediastínicos aumentados de tamaño. Corazón de tamaño normal. No se observa derrame pericárdico. Grandes vasos mediastínicos de trayecto y calibre normal. Placas de ateroma con algunas calcificaciones en aorta. Las vértebras de T1, T2, T4, T6, T7, y de T10 a T12 muestran lesiones escleróticas extensas, las que en algunos niveles se extienden hasta los elementos posteriores, observándose raquiestenosis en T11.

Impresión:
Nódulos pulmonares bilaterales compatibles con implantes secundarios. Lesiones vertebrales múltiples escleróticas de aspecto metastático. Ateromatosis aórtica.